Tomografía computada de tórax

Hallazgos:
Vía aérea principal permeable. No se observan focos de condensación. Persiste nódulo pulmonar paracisural en el segmento superior del lóbulo inferior izquierdo de 6 mm, sin cambios respecto a examen previo. Grandes vasos mediastínicos de calibre normal. Cisura de la acigos y arteria subclavia derecha aberrante, como variantes anatómicas. Corazón de tamaño normal. No se observan linfonodos mediastínicos ni hiliares aumentados de tamaño.

Impresión:
Examen sin evidencias de diseminación intratorácica de enfermedad de base. Nódulo pulmonar paracisural izquierdo estable en tamaño, con aspecto de linfonodo intrapulmonar.